Hallazgos:
Árbol tráqueo bronquial principal permeable. Mínimos cambios cicatriciales pleuro-pulmonares en ambos ápices pulmonares. Bronquiectasias y bronquielectasias por tracción de distribución subpleural de predominio en los lóbulos inferiores, mayor a derecha, asociado a tenue retículo periférico. Se evidencia panal de distribución parcheada en ambos pulmones. No se identifican imágenes de condensación, derrame pleural ni neumotórax. Corazón de tamaño normal. Pericardio sin alteraciones. Grandes vasos mediastínicos de trayecto y calibre conservados. Placas ateromatosas calcificadas en el arco aórtico, aorta descendente y ramas supraaórticas. No se identifican linfonodos mediastínicos aumentados de tamaño. Esqueleto torácico sin lesiones traumáticas ni infiltrativas. Espondilosis dorsal.

Impresión:
Enfermedad pulmonar difusa con patrón de UIP. Ateromatosis aórtica.